Descripción de hallazgos:
Árbol tráqueo-bronquial principal de calibre normal y permeable. Extenso enfisema panlobulillar que predomina en los lóbulos superiores, con formación de bullas de hasta 10 cm a derecha. Lo anterior se asocia a tractos parenquimatosos densos, con bronquioloectasias por tracción, a nivel del lóbulo superior izquierdo, con retracción ipsilateral del mediastino. Extensa condensación pulmonar que compromete todo el lóbulo superior izquierdo, con niveles hidroaéreos en el interior. No hay derrame pleural ni neumotórax. Aorta toráxica, troncos arteriales supra aorticos y arteria pulmonar de calibre normales y permeables. Corazón de tamaño normal, sin derrame pericardico. Adenopatía paratraqueal izquierda de 12 mm y aumento en el numero de los linfonodos del espacio prevascular y ventana aorto pulmonar. En cortes abdominales superiores, se identifica dilatación de la vía biliar intra y extrahepática, esta ultima de hasta 18 mm en colédoco proximal. Nódulo suprarrenal derecho con 17 UH sin contraste. Contenido denso vesicular de 3 cm, compatible con cálculo.

Impresión:
Condensación de aspecto neumónico del todo el LSI, asociado a niveles hidroaéreos. Extenso enfisema panlobulillar. Adenopatias mediastínicas de naturaleza indeterminada. Dilatación de la vía biliar intra y extrahepaticas sin un factor obstructivo evidente por este método. Colelitiasis. Nódulo suprarrenal derecho, de naturaleza indeterminada, caracterizar con RM.